Tomografía computada de tórax
Descripción de hallazgos: Árbol tráqueo-bronquial principal permeable. Tubo traqueal bien situado a 40 mm de la carina. Los bronquios para segmentos basales del LII se presentan ocupados por material compatible con impactación mucosa. Opacidades en vidrio esmerilado y nódulos centrolobulillares asociado a algunas áreas de ocupación del espacio aéreo, principalmente en el lóbulo medio y lóbulos inferiores, de probable origen inflamatorio infeccioso. Derrame pleural bilateral de moderada cuantía mayor a derecha- asociado a atelectasias pasivas bibasales. Derrame pericárdico leve. Neumotórax izquierdo de leve cuantía con gas principalmente en región apical y pleurostomía con extremo distal adyacente al segmento anterior del lóbulo superior izquierdo. Corazón de tamaño normal. Placas ateromatosas calcificadas de arterias coronarias. Catéter venoso central derecho con extremo distal en aurícula derecha y catéter venoso central izquierdo con extremo distal en vena braquiocefálica izquierda. Grandes vasos mediastínicos de calibre y trayecto conservado. Placas ateromatosas calcificadas de pared aórtica y vasos supraaórticos. Linfonodos de hasta 10 mm en región subcarina, paratraqueal y subaórtica. Sonda enteral avanzada al estómago.
Impresión diagnóstica: Opacidades multifocales de relleno alveolar compatible con focos neumónicos. Derrame bilateral de moderada cuantía asociado a atelectasias pasivas. Neumotórax izquierdo leve. Derrame pericárdico leve. Ateromatosis aórtica, vasos supraaórticos y arterias coronarias.